INFORME DE TC DE TÓRAX

ANTECEDENTES CLÍNICOS:
Trombosis portal con extensión mesentérica.

DESCRIPCIÓN DE HALLAZGOS:
Tubo traqueal bien situado. Tráquea y bronquios permeables. Atelectasias basales bilaterales mayor a derecha. Leve derrame pleural izquierdo. No se observan focos de condensación. Vía venosa con extremo en aurícula derecha. Arteria pulmonar de calibre conservado. Aorta torácica de calibre normal. Placas de ateroma en la pared aórtica y arterias coronarias. Corazón de tamaño normal. No se observan adenopatías mediastínicas. Linfonodos cervicales inferiores y axilares normales. Estructura ósea sin lesiones destructivas o infiltrativas.

IMPRESIÓN:
Atelectasias basales bilaterales Leve derrame pleural izquierdo.